Descripción de hallazgos:
Tráquea y bronquios principales permeables. Campos pulmonares sin imágenes de condensación ni nódulos mayores de 4 mm. Atelectasias subsegmentarias en língula y lóbulo medio. Superficies pleurales y pericardio sin alteraciones. Corazón de tamaño normal. Grandes vasos mediastínicos de trayecto y calibre normales. No se observa linfonodos mediastínicos ni axilares aumentados de tamaño. Imágenes nodulares con calcificaciones a nivel de tejido glandular mamario derecho. Lesiones osteolíticas multisegmentarias a nivel de en vértebras dorsales, esternón y arcos costales, con algunas fracturas costales de aspecto antiguo. Adecuado alineamiento del muro posterior. No se observa colapso de cuerpos vertebrales. Imagen hipodensa de 9 mm en el segmento hepático VI. Linfonodo retroperitoneal izquierdo de 12 mm, por debajo del hilio renal.

Impresión:
Lesiones óseas líticas compatibles con implantes secundarios. Lesión focal hepática de naturaleza indeterminada y adenopatía retroperitoneal izquierda.